Informe de TC de tórax
Hallazgos: Árbol traqueo-bronquial principal permeable. Pulmones sin imágenes de condensación. Nódulos pulmonares sólidos de 5 mm en el segmento basal lateral del LID (imagen 209) y otro de 4 mm en el segmento basal antero-medial del LII (imagen 163), sin cambios significativos. No se identifica un nódulo pequeño subpleural del segmento basal posterior del LID, visualizado en estudio previo. Leve enfisema pulmonar paraseptal. Atelectasias subsegmentarias bibasales. Superficies pleurales y pericardio sin alteraciones. Corazón de tamaño normal. Calcificaciones coronarias y de planos valvulares aórtico y mitral. Grandes vasos mediastínicos de trayecto y calibre normales. Ateromatosis mixta aórtica, con placas hipodensas ulceradas en la aorta descendente, sin cambios. No se observa linfonodos mediastínicos ni axilares aumentados de tamaño. Esqueleto torácico sin lesiones infiltrativas ni traumáticas. Acuñamiento anterior del cuerpo vertebral T6, sin cambios. Nódulos tiroideos sin cambios.
Impresión: Pequeños nódulos pulmonares sin cambios respecto a estudio previo. Ateromatosis aorto-coronaria con placas ulceradas en la aorta descendente, sin variaciones. Enfisema pulmonar. Acuñamiento vertebral dorsal. Nódulos tiroideos.